TC de tórax
Hallazgos: Adecuado contraste de arteria pulmonar y ramas principales. Dilatación y defectos de llene que comprometen la rama pulmonar derecha, con extensión a ramas segmentarias y subsegmentarias y las ramas lobares izquierdas, con extensión a sus ramas distales, compatibles con trombos. Tronco de la arteria pulmonar mide 28 mm. Corazón aumentado de tamaño, con crecimiento de las cámaras derechas y una relación VD - VI mayor a 1. Calcificaciones en plano valvular aórtico y mitral. Calcificación de arterias coronarias. Aorta de calibre normal, con placas de ateroma calcificadas parietales. Linfonodos mediastínicos de tamaño normal. Vía aérea principal permeable. No se observa focos de condensación. Opacidades en vidrio esmerilado pulmonares bilaterales de distribución en parche, mayores en el lóbulo superior izquierdo. Opacidad nodular con halo en vidrio esmerilado en el segmento anterior del lóbulo superior izquierdo de 9 mm. No se observa derrame pleural. Esqueleto torácico sin lesiones destructivas. Aumento de tamaño de la glándula tiroides. Calcificaciones en los senos renales. Moderada dilatación de la vía biliar extrahepática y formación quística de 20 mm, en relación a la cabeza del páncreas, descritos en TC de abdomen del 2012.
Impresión diagnóstica: Tromboembolismo pulmonar bilateral central, lobar, segmentario y subsegmentario bilateral de aspecto agudo, con signos de sobrecarga ventricular derecha. Opacidades en vidrio esmerilado pulmonares bilaterales, que pudieran corresponder a áreas de hemorragia alveolar. Nódulo pulmonar izquierdo de naturaleza indeterminada. Ateromatosis cálcica aortocoronaria. Bocio.